HALLAZGOS: Tráquea y bronquios principales permeables. Pulmones adecuadamente insuflados, no se observa condensaciones. Nódulo sólido poligonal, en la periferia del segmento basal anterior del LID de 5mm (imagen 194), sin cambios. Nódulo sólido en el segmento basal lateral de LID de 3mm (imagen 150) , sin cambios. Nódulo sólido en el segmento basal lateral del LII de 3 mm (imagen 199), sin cambios. Nódulo sólido en el segmento medial del LM de 3 mm (imagen 160), sin cambios. Nódulo calcificado en la língula de 3 mm, benigno (imagen 175), sin cambios. No se observa engrosamiento pleural ni derrame. Adenopatías paracardíacas derechas de hasta 8 mm, sin cambios significativos. Ha aumentado de tamaño una adenopatía en cadena mamaria interna derecha, mide aproximadamente 18 mm versus 12 mm en examen previo. Corazón de tamaño normal. No se observa derrame pericárdico. Grandes vasos de calibre y trayecto conservado. Esqueleto torácico sin lesiones destructivas ni infiltrativas evidentes. Catéter central izquierdo con extremo distal insinuado en aurícula derecha.
IMPRESIÓN: Aumento de tamaño de adenopatía mamaria interna derecha. Adenopatías paracardíacas derechas, estables. Pequeños nódulos pulmonares bilaterales, estables.